Tomografía computada de tórax

Descripción de hallazgos:
Examen limitado por artefacto de movimiento respiratorio. Vía aérea principal permeable. No se observa focos de condensación. Atelectasia basal periférica del lóbulo inferior izquierdo. Patrón micronodular centrolobulillar de predominio superior bilateral. Leve derrame pleural izquierdo. Grandes vasos mediastínicos de calibre normal. Corazón de tamaño normal. Calcificaciones en arterias coronarias. No se observa derrame pericárdico. Pequeña hernia hiatal por deslizamiento. Linfonodos subcarinales, hiliar derecho y retrocrural derecho de hasta 12 mm. Sin lesiones óseas de carácter agresivo.

Impresión:
Signos de panbronquiolitis. Pequeñas adenopatías hiliar derecha y mediastínicas. Leve derrame pleural izquierdo. Ateromatosis coronaria. Pequeña hernia hiatal.